TOMOGRAFÍA COMPUTADA DE TÓRAX

HALLAZGOS:
Proceso inflamatorio agudo sin foco, Obs neumonía, hernioplastía incisional. Se compara con tomografía del 24 de octubre. Hallazgos. Traqueostomía, bien posicionada. Algunas secreciones en la carina. Vía aérea principal permeable. Atelectasia parcial de los lóbulos inferiores y la língula. El foco condensación apical del lóbulo superior derecho y el pequeño foco peribroncovascular del lóbulo superior izquierdo actualmente corresponden a vidrio esmerilado pero han aparecido en todo el lóbulo superior derecho nódulos centrolobulillares confluentes, que posiblemente reflejan un proceso inflamatorio - infeccioso. Ha disminuido el derrame pleural bilateral, actualmente leve. Grandes vasos mediastínicos permeables. Dilatación de la arteria pulmonar conocida. Corazón sin cambios. Leve derrame pericárdico. Linfonodos mediastínicos también sin cambios. Resto del estudio sin variaciones significativas que consignar.